Descripción de hallazgos: Árbol traqueo bronquial principal permeable. No se observa focos de condensación ni nódulos pulmonares sospechosos. Pequeños nódulos calcificados de 2 mm, en el lóbulo superior derecho (imagen 126), en el lóbulo inferior derecho (imagen 166) y en segmento lingular (imagen 151), benignos, sin cambios. Tenue opacidad nodular en vidrio esmerilado de 3 mm en el segmento posterior del lóbulo superior derecho (imagen 129), posiblemente inflamatoria. Pequeño nódulo cisural menor, de 5 mm, sin cambios. Superficie pleural sin alteraciones evidentes. Corazón de tamaño normal. No se observa derrame pericárdico. Grandes vasos mediastínicos permeables y de calibre conservado. No se observa linfonodos mediastínicos aumentados de tamaño. Esqueleto torácico sin lesiones destructivas. Nódulo tiroideo izquierdo de 7 mm, sin cambios. Nódulo en el tejido adiposo subcutáneo de la región pectoral derecha, inespecífico y sin cambios. Pequeñas calcificaciones en la mama derecha. Reservorio de quimioterapia subcutáneo pectoral derecho con extremo distal de catéter en vena cava superior.
Impresión: Examen sin evidencia de diseminación secundaria y sin cambios significativos.